Hallazgos: Árbol traqueo-bronquial principal permeable. Pulmones adecuadamente insuflados, sin imágenes de condensación ni nódulos sospechosos. Superficies pleurales y pericardio sin alteraciones. Corazón de tamaño normal. Grandes vasos mediastínicos de trayecto y calibre normales. Ateromatosis aórtica. No se observan linfonodos mediastínicos aumentados de tamaño. Esqueleto torácico sin lesiones. Foco de enostosis en el cuerpo vertebral de T3. De forma incidental se observa lesión de aspecto quístico en el lóbulo hepático izquierdo.
Impresión: Examen negativo para COVID -19. Ateromatosis aórtica. NOTA: en etapas iniciales de la enfermedad este examen puede ser normal (ausencia de alteraciones).